Hallazgos:
Vía aérea principal permeable. No se observa condensaciones, focos de vidrio esmerilado ni nódulos pulmonares de carácter sospechoso. Grandes vasos mediastínicos de calibre normal. Calcificaciones parietales aórticas. Corazón de tamaño normal, no se observa derrame pericárdico. Nódulo sólido redondo bien delimitado de 14 x 14 mm en el mediastino prevascular izquierdo, delante del arco aórtico, no presenta calcificaciones, áreas hipodensas ni alteración del tejido adiposo circundante. No se observa otros nódulos mediastínicos o adenopatías. No se observa lesiones óseas de aspecto agresivo. Disminución difusa de la densidad hepática. Pequeña lesión focal hepática hipodensa de 8 mm en el segmento V, inespecífica.

Impresión diagnóstica:
Nódulo mediastínico anterior, que puede corresponder a timoma. Ateromatosis aórtica. Esteatosis hepática difusa.